Hallazgos: Examen técnicamente adecuado, con buena opacificación del tronco arterial pulmonar y sus ramas. En defecto de llene de la arteria segmentaria para el segmento basal anteromedial del lóbulo inferior izquierdo, parcialmente recanalizado, sin dilatación de el bazo. No se reconocen otros defectos de llene en la rama arterial pulmonar. El tronco de la arteria pulmonar mide 26 mm. Leve aumento de tamaño del corazón, con aparente adelgazamiento de la pared del VI cercana al ápex ¿Infarto antiguo? Superficie pericárdica sin alteraciones. Leve derrame pleural derecho. Linfonodos mediastínicos de aspecto reactivo, sin reconocer adenopatías. Esófago dilatado, con contenido alimentario. Grandes vasos mediastínicos de trayecto y calibre normales. Tráquea y bronquios principales permeables. Engrosamiento bronquial bilateral. Enfermedad pulmonar difusa, fibrosante, conocida, con focos de condensación - Atelectasia en ambos segmentos basales. Además se identifican opacidades centrolobulillares en el aspecto anterior del lóbulo superior derecho, lóbulo medio y língula. Nódulo pulmonar subsólido de 9 mm en el segmento posterior del lóbulo superior derecho (imagen 112), no visible último estudio. Aplastamiento del cuerpo vertebral de las vértebras T6 y T9, que determina aumento de la cifosis dorsal.
Impresión: Tromboembolismo pulmonar de aspecto crónico en la arteria segmentaria basal anteromedial del lóbulo inferior izquierdo. Enfermedad pulmonar difusa fibrosante conocida, con aparición de focos de condensación en ambas bases y áreas de vidrio esmerilado, de aspecto inflamatorio - Infeccioso. Leve derrame de pleural derecho. Nódulo pulmonar subsólido en el lóbulo superior derecho, inespecífico. Fracturas por aplastamiento de cuerpos vertebrales T6 y T9 no visible en estudio previo..